INFORME DE TC DE TÓRAX

HALLAZGOS:
Árbol tráqueo bronquial principal permeable. Pequeño traqueocele posterior derecho supraesternal. No se observan imágenes de condensación ni nódulos mayores a 4 mm. Engrosamiento subpleural y retraccion en ambos vértices pulmonares y en el aspecto lateral superior del hemitorax derecho, residual, asociado a escasas atelectasias pasivas. No se observa derrame pleural. Corazón aumentado de tamaño a expensas de las cavidades derechas, con calcificaciones valvulares mitral y aórtica. Derrame pericárdico leve. Dilatación del tronco de la arteria pulmonar que mide 40 mm., asociado a dilatación de sus ramas derechas e izquierdas y segmentarias, las que muestran calcificacion ateromatosa distal. Placas ateromatosas calcificadas aorto-coronaria, vasos supraaórticos y de arteria pulmonar. Linfonodos calcificados mediastínicos en región retrotraqueal, paratraqueal inferior derecha, subcarinal y paratraqueal superior derecha, el de mayor tamaño mide 12 mm. Esqueleto torácico sin lesiones destructivas. Vesícula con múltiples cálculos en su interior y calcificaciones parietales. Calcificaciones vasculares en la pared torácica anterior. En estudio angiográfico no se observan defectos de llene endoluminales en el árbol arterial pulmonar sugerentes de trombos agudo ni crónico.

IMPRESIÓN DIAGNÓSTICA:
Dilatación del tronco de la arteria pulmonar y de las cavidades derechas, asociado a calcificaciones parietales de la arteria pulmonar que corresponden a signos de hipertensión pulmonar de larga data. Ateromatosis cálcica aorto-coronaria, vasos supra aórticos y arteria pulmonar. Colelitiasis y vesícula en porcelana.